TOMOGRAFÍA COMPUTADA DE TÓRAX

HALLAZGOS:
Gran dilatación fusiforme de la raíz de la aorta y de la aorta ascendente proximal con calcificaciones parietales. Medidas de los diámetros aórticos: SEGMENTO Medida (mm) Anillo valvular aórtico 37 Porción sinusal 69 Unión sino-tubular 60 Aorta ascendente proximal 33 Aorta ascendente distal 28 Arco aórtico transverso 26 Arco aórtico distal 25 Istmo 22 Aorta descendente 25 Aorta infradiafragmática 22 Aorta a la altura del tronco celiaco 20 Aorta a la altura de la arteria mesentérica superior 21 Aorta a la altura de las arterias renales 17 Aorta infrarrenal 17 Tronco de la arteria pulmonar de 24 mm de diámetro, valor en rango normal. Dilatación del ventrículo izquierdo. Linfonodos mediastínicos de tamaño normal. Árbol traqueo-bronquial principal permeable. Nódulo pulmonar de 4 mm en el segmento basal lateral del LII. Superficies pleurales y pericardio sin alteraciones. Esqueleto torácico sin lesiones.

IMPRESIÓN:
Dilatación fusiforme de la raíz de la aorta y de la aorta ascendente, cuyo mayor diámetro es de 68 mm. Dilatación del ventrículo izquierdo. Nódulo pulmonar de naturaleza indeterminada en el LII.